TC de tórax

Hallazgos:
Vía aérea principal permeable. No se observa imágenes de condensación. Pequeño nódulo paracisural derecho de 3 mm. Nódulo de 4 mm en segmento apical del lóbulo superior derecho. No se observa derrame pleural ni neumotórax. Grandes vasos mediastínicos de trayecto y calibre normales. Corazón de tamaño normal. No se observan linfonodos mediastínicos mayores de 10 mm.

Impresión:
Nódulos pulmonares derechos de naturaleza indeterminada.